TOMOGRAFÍA COMPUTADA DE TÓRAX

DESCRIPCIÓN DE HALLAZGOS:
Han disminuido de tamaño los focos de condensación conocidos, con dominante en el ápice derecho y otros más pequeños en el lóbulo superior izquierdo. Leve aumento del derrame pleural derecho y similar cuantía del leve derrame pleural izquierdo, ninguno presenta signos de loculación. No han aparecido neumotórax. Aumento tamaño cardíaco a expensas de las aurículas. Defecto de llene en la orejuela izquierda compatible con un trombo. No se identifica derrame pericárdico. Grandes vasos mediastínicos de calibre normal. Persiste dilatación de la arteria pulmonar , mide 36 mm. Persisten linfonodos mediastinicos aumentado de tamaño, con modo ejemplo a nivel paratraqueal derecho de hasta 15 mm. Resto sin cambios.

IMPRESIÓN:
Disminución de tamaño de los focos de condensación del lóbulo superior derecho e izquierdo conocidos. Leve aumento del derrame pleural derecho, actualmente moderado e izquierdo sin cambios. Trombo en la orejuela izquierda. Resto sin cambios.